Informe de TC de tórax

Hallazgos:
Tráquea y bronquios centrales permeables, oclusión del bronquio lobar inferior derecho. Hay una gran masa con áreas hipodensas, posiblemente necróticas que reemplaza gran parte del lóbulo inferior derecho, moderado derrame pleural bilateral mayor a derecha que no puede ser caracterizado en este estudio no contrastado. Compromiso pulmonar difuso caracterizado por pequeños nódulos, engrosamiento de septo interlobulillares, bilateral y simétrica, compatible con linfangitis carcinomatosa. En el mediastino se observan numerosas adenopatías paratraqueales superiores e inferiores y subcarinales y desplazamientos de estructuras hacia la izquierda. Derrame pericárdico leve. En el cuerpo vertebral D3 se ve una lesión esclerótica. Aumento de volumen nodulares en la pared torácica anterior, compatible con implantes secundarios.

Impresión:
Signos de linfangitis carcinomatosa. Masa del lóbulo inferior derecho. Respecto a estudio previo disponible hay progresión del compromiso. Derrame pleural bilateral de moderada cuantía mayor a derecha. Adenopatías mediastínicas. Lesión vertebral sugerente de implante secundario.